Informe de TC de tórax
Hallazgos: Tráquea y bronquios principales permeables. Pulmones adecuadamente insuflados. No se observan focos de condensación. Enfisema paraseptal y centrolobulillar, de predominio en los segmentos superiores de los lóbulos inferiores, y en segmento ápico-posterior del lóbulo superior izquierdo. Finas atelectasias bibasales. No se observan nódulos pulmonares mayores a 4 mm. Pleuras y pericardios sin alteraciones. Corazón de tamaño normal. Grandes vasos mediastínicos de calibre y trayecto conservado. Pequeñas placas de ateroma calcificadas en la pared de la aorta descendente. Linfonodos mediastínicos e hiliares de aspecto y tamaño normal. Esqueleto torácico sin lesiones traumáticas ni infiltrativas evidentes. Imágenes renales bilaterales de aspecto quístico. La mayor se ubica en el riñón izquierdo y mide 6 cm.
Impresión: Enfisema pulmonar. Ateromatosis aórtica. Imágenes renales bilaterales de aspecto quístico.